ANTECEDENTES CLÍNICOS:
Sospecha de tromboembolismo pulmonar, politraumatismo, inmovilización prolongada. Se cuenta con exámenes previos.

DESCRIPCIÓN DE HALLAZGOS:
Artefacto por movimiento respiratorio y cardíaco, que degrada la calidad del estudio. El contraste de la arteria pulmonar está en rango límite, 200 UH. Estas condiciones, no se observa defectos de llene sugerentes de trombos en las ramas principales. El tronco arterial pulmonar mide 24 mm. Cámaras cardíacas de tamaño conservado, con relación VD/VI menor de 1. No se observa derrame pericárdico. Aorta torácica de calibre normal, permeable. No se observa adenopatías mediastínicas. Moderado derrame pleural izquierdo, sin signos de complicación. Vía aérea principal permeable. Atelectasia de gran parte del lóbulo inferior izquierdo. Atelectasias segmentarias en lóbulo inferior derecho y língula. No se observa nódulos pulmonares sospechosos. Fracturas costales izquierdas del tercero al octavo arco posteriores, algunas cabalgadas. Fractura longitudinal de la escápula izquierda, levemente desplazada. Disminución de altura cuerpos vertebrales dorsales medios. Fracturas de apófisis espinosas y apófisis transversas izquierdas dorsales, descritas previamente. Fractura antigua de clavícula izquierda.

IMPRESIÓN DIAGNÓSTICA:
Sin evidencias de tromboembolismo pulmonar. Moderado derrame pleural izquierdo. Atelectasia del lóbulo inferior izquierdo. Múltiples fracturas torácicas, según lo descrito.